Descripción de hallazgos: Examen técnicamente adecuado, con buena opacificación de la arteria pulmonar y sus ramas. Discreto aumento del diámetro de la rama segmentaria basal posterior derecha con defecto de llene hipodenso compatible con trombo agudo. No se observan otros defectos de llene en el árbol arterial pulmonar compatibles con trombos. Adyacente a este en el segmento basal posterior del lóbulo inferior derecho, se identifica un área de consolidación cuneiforme, de densidad heterogénea, rodeado de discreto vidrio esmerilado. No se identifica nódulos. Tronco de la arteria pulmonar de 28 mm de diámetro. Cámaras cardiacas aumentadas de tamaño a expensas de VI, con relación VD/VI < 1. Aumento de grosor de la pared del VI. Restantes vasos mediastínicos sin alteraciones. No se observa linfonodos mediastínicos aumentados de tamaño. Superficies pleurales y pericardio sin alteraciones. Árbol traqueo-bronquial principal permeable. Esqueleto torácico sin lesiones. Incidentalmente se aprecia la vesícula biliar normalmente distendida, con múltiples cálculos en su interior.
Impresión: Tromboembolismo pulmonar de aspecto agudo segmentario basal derecho con infarto - hemorragia pulmonar asociado, sin signos de sobrecarga ventricular derecha. Cardiomegalia, con dilatación e hipertrofia ventricular izquierda. Colecistolitiasis.